TOMOGRAFÍA COMPUTADA DE TÓRAX

DESCRIPCIÓN DE HALLAZGOS:
Tubo traqueal con su extremo a 3,5 cm de la carina. Catéter venoso yugular derecho con su extremo en vena cava superior. Dos tubos pleurales, el derecho en relación a la cisura mayor, con su extremo en el aspecto posterior del tercio superior del hemitórax, y el izquierdo con su extremo hacia el vértice. Signos de cervicotomía con esofagectomía, incisión de la línea media supraumbilical y esternotomía media con ascenso gástrico retroesternal y esófago-gastro-anastomosis con suturas metálicas. En relación a esta última se observa líquido, que se extiende hacia caudal en el mediastino anterior. Leve neumomediastino. Se observa distensión del estómago con líquido y gas. Este ocupa la mitad anterior del hemitórax izquierdo y comprime el pulmón, con atelectasia compresiva del parénquima pulmonar adyacente. Atelectasias subsegmentarias basales posteriores derechas. Condensación del lobulo inferior izquierdo. No se observa derrame pleural ni neumotórax. Árbol tráqueo-bronquial principal permeable. Corazón de tamaño normal. Extenso enfisema de la pared torácica anterior.

IMPRESIÓN:
Distensión gástrica con líquido y gas, sin un factor obstructivo evidente, provocando compresión del pulmón izquierdo. Leve cantidad de líquido y gas mediastínicos, esperable a cuatro días de la cirugía. Condensación del lóbulo inferior izquierdo.